Tomografía computada de tórax
Descripción de hallazgos: Árbol traqueo-bronquial principal permeable. Tubo endotraqueal bien situado. Pulmones adecuadamente insuflados, sin imágenes de condensación ni nódulos. Atelectasias subsegmentarias en las porciones declives de ambos pulmones. Densidad en vidrio esmerilado, periférica, en el segmento posterior del LSI, inespecífica. Superficies pleurales y pericardio sin alteraciones. Corazón de tamaño normal. Grandes vasos mediastínicos de trayecto y calibre normales. Catéter venoso central subclavio derecho con su extremo en aurícula derecha. No se observan linfonodos mediastínicos aumentados de tamaño. No se observa neumotorax ni derrame pleural. Esqueleto torácico sin lesiones.
Impresión: Atelectasias pulmonares subsegmentarias bilaterales. Pequeña pacidad pulmonar en vidrio esmerilado del LSD, inespecifica.